TOMOGRAFÍA COMPUTADA DE TÓRAX

DESCRIPCIÓN DE HALLAZGOS:
Tráquea y bronquios permeables. Adyacente al segmento apical del lóbulo superior derecho se encontró una opacidad bien delimitada, que mide 2,7 cm, forma ángulos obtusos con la interfase pleural por lo que impresiona extrapulmonar, su densidad es de aproximadamente 20 UH, y no realza tras el contraste, se continúa con un trayecto hipodenso con la articulación entre la primera costilla y el esternón en la cual demuestra cambios degenerativos. En el segmento lateral del lóbulo medio hay un nódulo subpleural no calcificado de 5 mm, y otros dos nódulos en este mismo segmento de 2 y 3 mm. Gruesas bandas atelectásicas bibasales. La aorta y la arteria pulmonar de calibre normal. No hay adenopatías mediastínicas. No hay derrame pericárdico. Cambios de aspecto inflamatorio en torno a la articulación esterno-clavicular derecha.

IMPRESIÓN:
Nódulo adyacente al lóbulo superior derecho que impresiona extrapulmonar, dependiente de primera articulación costoesternal, plantea quiste sinovial versus colección. Cambios de aspecto inflamatorio en torno a articulación esterno-clavicular derecha. Atelectasias bibasales. Nódulos indeterminados del lóbulo medio.